INFORME DE TC DE TÓRAX
ANTECEDENTES CLÍNICOS: Control nódulo pulmonar, leucemia linfoblástica aguda en quimioterapia. Se compara con examen de mayo de 2017.
HALLAZGOS: Vía aérea principal permeable. No se observa focos de condensación. Persisten algunas atelectasias en banda en el lóbulo inferior derecho y la língula. El nódulo del lóbulo superior izquierdo previamente descrito se ha resuelto, persistiendo en su lugar una opacidad muy tenue en vidrio esmerilado. No han aparecido otros nódulos. Derrame pleural laminar derecho. Grandes vasos mediastínicos de calibre conservado. Corazón de tamaño normal. Leve derrame pericárdico. Catéter yugular derecho con extremo distal en vena cava superior. No se observa adenopatías mediastínicas, hiliares ni axilares. Pequeña hernia hiatal por deslizamiento. Persisten algunos focos blásticas en cuerpos vertebrales dorsales y lumbares, sin cambios.
IMPRESIÓN DIAGNÓSTICA: Resolución del nódulo pulmonar de lóbulo superior izquierdo. Derrame pleural laminar derecho y leve derrame pericárdico. Pequeña hernia hiatal. Resto sin variaciones.